TC de tórax
Descripción de hallazgos: Tráquea y bronquios principales permeables. Pulmones bien insuflados, con mínimo enfisema en los lóbulos superiores. No observo nódulos pulmonares mayores de 4 mm. Pequeñas opacidades triangulares subpleurales en ambos lóbulos inferiores. No observo adenopatías mediastínicas. La aorta torácica con calcificación parietal leve.
Impresión: Sin evidencias de diseminación torácica.